TC de tórax
Hallazgos: Árbol traqueo-bronquial principal permeable, con escasas secreciones en tráquea. No se identifican imágenes de condensación ni nódulos de aspecto sospechoso. Nódulo sólido con densidad de partes blandas de 18 mm y patrón de calcificación central benigno, ubicado en el segmento superior del lóbulo inferior derecho. Pequeño granuloma calcificado de 2 mm en lóbulo medio. No se identifica derrame pleural ni neumotórax. Corazón de tamaño normal. Calcificaciones en arterias coronarias. Pericardio fino, sin derrame. Grandes vasos mediastínicos de trayecto y calibre normales. Ateromatosis parcialmente calcificada en aorta y origen de ambas arterias subclavias. No se observan linfonodos mediastínicos de 10 mm. Alteración difusa de la densidad ósea de los cuerpos vertebrales. Nódulo tiroideo hipodenso de 9 mm en lóbulo derecho.
Impresión: Estudio pulmonar sin signos de diseminación torácica. Nódulo pulmonar derecho, con patrón de calcificación probablemente benigno. Ateromatosis aortocoronaria y de vasos supraaórticos. Alteración difusa de la densidad ósea de la columna vertebral. Eventualmente estudiar de forma dirigida de estimarse necesario. Nódulo tiroideo derecho.